Hallazgos: Vía aérea principal permeable. Tubo traqueal en posición baja, a 11 mm de la carina. Atelectasia parcial de los lóbulos inferiores. No se observa focos de condensación. Vidrio esmerilado peribroncovascular en los segmentos apicales de los lóbulos superiores, inespecífico. Imágenes densas en el espesor del parénquima del segmento basal posterior del lóbulo inferior izquierdo, inespecíficas, estaban presentes en examen previo. No se observa derrame pleural, neumotórax ni neumomediastino. Grandes vasos mediastínicos permeables, de calibre normal. Corazón de tamaño normal, no se observa derrame pericárdico. Várices periesofágicas. No se observaron adenopatías. Sin lesiones óseas traumáticas nuevas ni destructivas. Secuela de fractura del tercio medio de la clavícula derecha.